Descripción de hallazgos:
Tráquea y bronquios principales permeables. No se observa focos de condensación. Pequeños nódulos poligonales de hasta 3 mm en lóbulo superior derecho y lóbulo medio, sin cambios. (Imágenes 134 y 184) y que tampoco han variado respecto al 2017. No han aparecido nuevos nódulos. Persisten las tenues densidades micronodulares en vidrio esmerilado periféricas de predominio en los lóbulos superiores. Trazas de enfisema centrolobulillar y paraseptal leve. Superficies pleurales y pericardio sin alteraciones. Grandes vasos del mediastino permeables y de calibre normal. Placas ateromatosas cálcicas en la aorta y arterias coronarias. Corazón de tamaño normal. No han aparecido adenopatías mediastínicas ni hiliares Esqueleto óseo torácico sin lesiones de aspecto agresivo.

Impresión diagnóstica:
Examen sin hallazgos sugerentes de diseminación torácica. Leve enfisema pulmonar y signos de bronquiolitis respiratoria relacionados al hábito tabáquico. Ateromatosis aortocoronaria.